TOMOGRAFÍA COMPUTADA DE TÓRAX
HALLAZGOS: Examen tecnicamente adecuado. Se observan defectos de llene compatibles con trombos a nivel de la a arteria pulmonar derecha y de la rama para el lóbulo inferior y la língula de la arteria pulmonar izquierda y sus ramas. El tronco de a arteria pulmonar mode 28 mm. La relaación VD / VI es mayor a 1, lo que traduce sobrecarga de ventrículo derecho. Árbol tráqueo-bronquial principal permeable. Grandes vasos mediastínicos de trayecto y calibre normal. Foco de condensación cuneiforme, de base pleural en el segmento basal posterior del lóbulo inferior izquierdo, sugerente de infarto pulmonar. Bandas atelectásicas basales izquierdas. Nódulo de 6 mm en la periferia del segmento basal lateral del LII No se observa derrame pleural. No se observa linfonodos mediastínicos aumentados de tamaño. Cambios degenerativos de la columna dorsal.
IMPRESIÓN: Tromboembolismo pulmonar según lo descrito. Con hallazgos sugerentes de sobrecarga de ventrículo derecho. Imagen compatible con infarto pulmonar a nivel del segmento basal posterior del lóbulo inferior izquierdo.